Hallazgos:
Tráquea y bronquios permeables. Signos de lobectomía inferior izquierda No se observan imágenes de condensación ni nódulos sospechosos. Engrosamiento difuso de la pleura parietal anterior izquierda de aspecto residual, sin cambios. Corazón de tamaño normal. Leve cantidad líquido pericárdico. Grandes vasos mediastínicos de calibre y trayecto conservados. Tronco de la arteria pulmonar mide 23 mm. Dilatación de las arterias bronquiales. No se observan linfonodos mediastínicos aumentados de tamaño. Se observan destructivas en el esqueleto torácico.

Impresión diagnóstica:
Examen sin evidencia de recidiva o diseminación secundaria en el tórax.